INFORME DE TC DE TÓRAX
DESCRIPCIÓN DE HALLAZGOS: Estudio con abundantes artefactos por movimiento respiratorio y adquisición en espiración, en estas condiciones: Arbol traqueo-bronquial principal permeable. No se observan imágenes de condensación ni nódulos de aspecto sospechoso. Imágenes en vidrio esmerilado periféricas predominantemente de lóbulos inferiores, posiblemente secundario a hipoventilación. Leve enfisema centrolobulillar de predominio de lóbulos superiores. No se identifica derrame pleural. Pericardio sin alteraciones. Corazón aumentado de tamaño a expensas de las aurículas. Ateromatosis de arterias coronarias. El tronco de la arteria pulmonar mide 30 mm. El resto de los grandes vasos mediastínicos de calibre y trayecto normales. Calcificaciones parietales de aorta y troncos supraaórticos. No se identifican linfonodos mediastínicos aumentados de tamaño. Saliente de perfil sacular de la pared lateral derecha del tercio medio del esófago, con contenido alimentario. Tiroides aumentada difusamente de tamaño, con nódulo en lóbulo izquierdo de 13 mm. Imagen densa en arco anterior del 3º arco costal izquierdo que impresiona corresponder a foco de enostosis. Fracturas antiguas costales derechas. No se identifica lesiones de aspecto agresivo.
IMPRESIÓN: Mínimo enfisema pulmonar. Divertículo esofágico. Ateromatosis aorto-coronaria y de troncos supraaórticos. Bocio y nódulo tiroideo izquierdo.